INFORME DE TC DE TÓRAX

DESCRIPCIÓN DE HALLAZGOS:
Árbol tráqueo bronquial principal permeable. Corazón de tamaño normal. Pericardio sin alteraciones. Aorta y tronco supra aórtico principales permeables, de calibre normal. Linfonodos mediastínicos sin alteraciones. No identifico focos de condensación. Pequeño nódulo de 3 mm basal posterior derecho, ya presente en estudio previo. No se identifica aparición de nuevos nódulos pulmonares. En forma bilateral se identifica engrosamiento pleural nodular y en placa, no calcificadas, de hasta 11 mm de espesor, con calcificación puntiforme, sin variaciones significativas respecto a estudio previo disponible de Septiembre del 2009. No observo derrame pleural ni neumotórax. El examen con ventana ósea no demuestra hallazgos relevantes que consignar.

IMPRESIÓN DIAGNÓSTICA:
Examen sin evidencias de diseminación macroscópica pulmonar. Hallazgos compatibles con enfermedad pleural relacionada al asbesto, sin variaciones significativas respecto al estudio previo disponible. Nódulo calcificado basal derecho sin cambios respecto a examen previo.